TC de tórax
Hallazgos: Insuflación pulmonar adecuada. No se observa focos de condensación. El árbol traqueo bronquial principal se observa permeable. Finas bandas atelectásicas en el segmento basal posterior de ambos lóbulos inferiores. No se observa linfonodos mediastínicos aumentados de tamaño. Catéter de quimioterapia ingresando por subclavia izquierda con su extremo distal en vena cava superior. Cámaras cardíacas de tamaño normal. No se observa derrame pleural. Derrame laminar en seno costofrénico posterior derecho.